TC DE TÓRAX

HALLAZGOS:
Arteria pulmonar de calibre normal, con una densidad de 200 UH tras la administración de contraste, en estas condiciones no se observan defectos de llene sugerentes de tromboembolismo pulmonar. Aorta permeable, de calibre normal con algunas placas de ateroma calcificadas. Corazón de tamaño normal, con relación VD-VI menor que 1. No se observan otras adenopatías mediastínicas. Tráquea y bronquios principales permeables. No se observan focos de condensación ni masas pulmonares. Atelectasia redonda en aspecto anterior del lóbulo medio derecho asociado. Placas pleurales calcificadas y no calcificadas, algunas en relación al diafragma. Pequeños quistes subpleurales asociado a pequeños nódulos pulmonares. No se observa derrame pleural ni neumotórax. Calcificaciones en relación a la pared vesicular.

IMPRESIÓN:
Examen negativo para TEP. Signos de enfermedad pleural relacionada al asbesto. Elementos sugerentes de enfermedad intersticial difusa que en el contexto debe corresponder a asbestosis. Vesícula en porcelana.